Informe de TC de tórax
Descripción de hallazgos: Vía aérea principal permeable. Discreta disminución de calibre del bronquio lobar inferior izquierdo. Foco de condensación y atelectasia del lóbulo inferior izquierdo sin variaciones. Discreto aumento de tamaño del foco de condensación basal derecho. Enfisema paraseptal y centrolobulillar de predominio en lóbulos superiores. Banda lineal densa en el ápice del pulmón derecho de aspecto residual. Leve derrame pleural derecho y moderado a izquierda sin cambios significativos. No se observa neumotórax. Grandes vasos mediastínicos de trayecto y calibre conservados, con algunas placas de ateroma parietales aórticas. Corazón de tamaño conservado. Discreto aumento del derrame pericárdico. No se observan linfonodos mediastínicos mayores de 10 mm. Cambios post quirúrgicos en esófago distal, con signos de esófago-entero anastomosis. No se observa alteraciones circundantes a la anastomosis. Nódulo hipodenso tiroideo derecho de 13 mm. Cambios degenerativos en la columna dorsal. Fracturas costales.